TC DE TÓRAX

DESCRIPCIÓN DE HALLAZGOS:
Tubo orotraqueal con extremo distal en bronquio fuente derecho. Catéter de hemodiálisis con extremo distal en aurícula derecha. Árbol tráqueo-bronquial principal de calibre normal y permeable. Pulmones regularmente insuflados, con condensaciones atelectásicas en ambas bases. No hay derrame pleural ni neumotórax. Aorta toráxica, troncos arteriales supra aórticos y arteria pulmonar de calibre normales y permeables. Placas de ateroma calcificadas en aorta torácica y arterias coronarias. Corazón de tamaño normal, sin derrame pericardico. No se observa linfonodos mediastínicos mayores a 10 mm. Aumento de volumen en la región axilar y pectoral a izquierda, con área de mayor densidad de aproximadamente 18 x 8cm, parcialmente definida, asociada a aumento de la densidad del tejido adiposo adyacente. Se observa adecuado contraste a nivel de la arteria subclavia izquierda, con adecuada permeabilidad hacia distal. Presencia de prótesis a nivel braquial, permeable. No se identifican imágenes sugerentes de sangrado activo. No se logra visualizar adecuadamente vena subclavia y axilar izquierda, identificándose solo la subclavia previo a la desembocadura en la vena braquiocefálica.. Quiste renal izquierdo, con calcificaciones parietales y pared levemente engrosada, de 8cm. Disminución de tamaño renal bilateral. Calcificaciones en la pared vesicular.

IMPRESIÓN DIAGNÓSTICA:
Hallazgos compatibles con hematoma en la región pectoral y axilar izquierdas. Cambio de calibre V/s area de estenosis en segmento inmediatamente cefalico a prótesis vascular de hemodialiss Ateromatosis cálcica aórtica y de arterias coronarias. Condensaciones atelectásicas en ambas bases pulmonares. Signos de nefropatía crónica bilateral. Quiste renal izquierdo. Se sugiere controlar. Calcificaciones parietales vesiculares.